Tomografía computada de tórax
Antecedentes: Control insuficiencia respiratoria. Se compara con tomografía de tórax de hace 4 días.
Hallazgos: Tubo traqueal a 14 mm de la carina, en posición baja. Vía aérea permeable. Artefacto de movimiento, que limita parcialmente la evaluación, en este contexto se observa similar extensión del compromiso por vidrio esmerilado y leve menor densidad de los focos de condensación, que predominan en el lóbulo superior izquierdo. Leve derrame pleural bilateral, de similar cuantía. Aorta de calibre normal, con leve ateromatosis cálcica en el arco. Arteria pulmonar mide 32 mm. Aumento de tamaño de las cámaras cardíacas derechas. Vías venosas derechas e izquierda con sus extremos distales en vena cava superior. Resto del estudio sin nuevos hallazgos.
Impresión diagnóstica: Focos de condensación y vidrio esmerilado bilaterales, sin cambios significativos. Leve derrame pleural bilateral de similar cuantía. Crecimiento de las cámaras cardíacas derechas y aumento de calibre la arteria pulmonar. Considerar como signos de hipertensión pulmonar. Tubo traqueal en posición baja (a 14 mm de la carina).